TC de tórax

Descripción de hallazgos:
Ascenso del hemidiafragma izquierdo. Tráquea y árbol bronquial derecho permeables. Traqueoceles posterolaterales derechos. Extensa masa neoplásica que compromete la totalidad del hemitórax izquierdo, infiltra y comprime las estructuras bronquiales y bronquio fuente izquierdos, comprime la arteria pulmonar izquierda y sus principales ramas, así como las venas pulmonares superior e inferior izquierdas, la pleura mediastínica y el pericardio. También se identifica extensión del compromiso neoplásico pleuropulmonar hacia caudal, comprometiendo el diafragma, las partes blandas y el esqueleto de la pared costal y región paravertebral ipsilaterales con infiltración de los cuerpos vertebrales T12 y L1, e invasión parcial del canal espinal a través del canal foraminal a este último nivel. Múltiples nódulos pulmonares sólidos derechos de hasta 12 mm, de aspecto secundario. Alguna opacidad en vidrio esmerilado mal definidas en el segmento superior del lóbulo inferior derecho, inespecíficas. Derrame pleural bilateral de leve cuantía. No se observa líquido en el saco pericárdico. Corazón de tamaño normal. Aorta de calibre normal. Múltiples adenopatías mediastínicas paratraqueal superior derecha subcarinal e hiliares pulmonares bilaterales de hasta 11 mm. Fracturas patológicas vertebrales dorsales T8 y T6, con severo acuñamiento de ésta última.

Impresión:
Extensa masa neoplásica del hemitórax y izquierdo con extensión a las estructuras del mediastino de la pared costal toracoabdominal, según lo descrito. Nódulos pulmonares derechos y adenopatías mediastínicas y hiliares pulmonares bilaterales compatibles con metástasis. Múltiples lesiones óseas compatibles con implantes secundarios. Derrame pleural bilateral de leve cuantía.